TC de tórax

Hallazgos:
Árbol traqueo bronquial principal permeable, con calcificaciones en su pared. Distorsión de la arquitectura pulmonar, con bronquiectasias y bronquiolectasias por tracción de predominio en lóbulos superiores, asociado a opacidades reticulares, lineales e irregulares, sin cambios significativos. Persisten áreas de consolidación en relación a cisuras de los lóbulos superiores, de similar magnitud que en estudio previo. Pequeños focos de vidrio esmerilado en distribución parchada en lóbulos inferiores, sin cambios. Material de sutura en lóbulo superior derecho. Corazón de tamaño normal. Pericardio sin alteraciones Grandes vasos mediastínicos de trayecto y calibre normales. Placas de ateroma calcificadas aortocoronarias y de troncos supraaórticos. No se observa linfonodos mediastínicos mayores de 10 mm. Fractura por aplastamiento de T7, signos de espondilosis y osteocondrosis dorsal.

Impresión:
Enfermedad pulmonar difusa fibrosante, sin caracteres tomográficos de especificidad, estable. Focos de condensación bilaterales, sin cambios significativos. Resto sin cambios.